Tomografía computada de tórax

Hallazgos:
Árbol traqueo-bronquial principal permeable. Hacia las bases existe engrosamiento de la pared bronquial. Persisten el foco de condensación del segmento superior del lóbulo inferior izquierdo, las múltiples opacidades en vidrio esmerilado bilaterales con predominio en lóbulos superiores y de distribución peribroncovascular, asociado a nódulos en vidrio esmerilado, sin variación significativa respecto a estudio anterior. Ha aumentado el derrame pleural izquierdo, es de leve cuantía y se asocia a atelectasias pasivas basales. El derrame pleural derecho es discreto y persiste en similar cuantía respecto estudio anterior. Corazón de tamaño normal, pero con aumento relativo de tamaño de las cámaras derechas. Grandes vasos mediastínicos de trayecto y calibre conservados. El tronco de la arteria pulmonar es de calibre normal, mide 24 mm. No se identifican adenopatías hiliares ni mediastínicas.Linfonodos cervicales inferiores y axilares levemente aumentados de tamaño. Esqueleto torácico sin evidencia de lesión ósea traumática ni destructiva.

Impresión:
Foco de condensación en lóbulo inferior izquierdo asociado a opacidades y nódulos en vidrio esmerilado difusos bilaterales, ya visibles en estudio anterior y sin cambios significativos, probablemente de origen inflamatorio-infeccioso. Derrame pleural bilateral, leve a izquierda y discreto a derecha.